TC de tórax
Descripción de hallazgos: Examen limitado por artefacto de movimiento. Árbol traqueo-bronquial principal permeable. No se observan imágenes de condensación ni nódulos en el parénquima pulmonar. Tampoco hay evidencia de derrame pleural ni pericárdico. Tronco de la arteria pulmonar dilatado hasta 34 mm, con prominencia de ramas intrapulmonares. Aorta de calibre normal, con escasas placas de ateroma calcificadas. Corazón aumentado de tamaño, crecimiento de aurícula izquierda. No se observan linfonodos mediastínicos ni hiliares aumentados de tamaño. Esqueleto torácico sin lesiones traumáticas ni destructivas. Hígado disminuido de tamaño, con contorno micronodular.
Impresión: Signos de hipertensión pulmonar. Cardiomegalia. Ateromatosis aórtica. Signos de daño hepático crónico.